TC de tórax
Descripción de hallazgos: Árbol traqueo-bronquial principal permeable. Leve dilatación bronquial cilíndrica los lóbulos inferiores. Bandas parenquimatosas en los segmentos lateral del LM, lingular inferior y en los lóbulos inferiores, posiblemente atelectásicas. Quiste aéreo de pared fina pulmonar de 21 mm del segmento superior del LID, inespecífico. No se observa imágenes de condensación ni nódulos sospechosos. No se observa derrame pleural Corazón de tamaño normal. Pericardio fino, con mínimo derrame. Grandes vasos mediastínicos de trayecto y calibre normales. Tortuosidad de los troncos supra aórticos. Ateromatosis parcialmente calcificada del arco aórtico, aorta descendente y vasos supraórticos. No se observan linfonodos aumentados de tamaño. Esqueleto torácico sin lesiones de aspecto agresivo.
Impresión: Escasas bronquiectasias bibasales. Ateromatosis aórtica.